Tomografía computada de tórax
Hallazgos: Examen limitado por artefacto de movimiento respiratorio. Árbol tráqueo bronquial principal permeable. La valoración del parénquima pulmonar está limitada por artefacto de movimiento ya descrito, en estas condiciones impresiona patrón reticular fino de predominio periférico y basal sugerente de enfermedad intersticial con elementos fibrosis, inclusive área de paralización focal de segmento superior del lóbulo inferior izquierdo. No observo foco de condensación. No observo derrame pleural. Corazón globalmente aumentado de tamaño. Aorta elongada y tortuosa. Calcificaciones de las arterias coronarias. Calcificaciones ateromatosas del arco aórtico y aorta descendente. No observo adenopatías mediastínicas.
Impresión: Examen con limitaciones técnicas. Aspecto de enfermedad pulmonar intersticial con elementos de fibrosis. Ateromatosis aorto coronaria. Cardiomegalia global.